Tomografía computada de tórax

Descripción de hallazgos:
Vía aérea principal permeable. Traquea de morfología en vaina de sable, Leve engrosamiento de las paredes bronquiales en forma difusa. No se observa imágenes de condensación. Pequeñas opacidades nodulares y en vidrio esmerilado periféricas, asociadas a áreas de atrapamiento aéreo, discreto patron reticular periferico e interfases irregulares. Enfisema paraseptal leve. Pequeños nódulos pulmonares calcificados bilaterales, benignos. No se observa derrame pleural ni neumotórax. Grandes vasos mediastínicos de trayecto y calibre conservados, aorta toracica de calibre normal, con escasas placas calcificadas en el arco, segmento ascendente sin calcificacion. Corazón de tamaño normal. Extensas calcificaciones en arterias coronarias. No se observa linfonodos mediastínicos mayores de 10 mm. El tracto de salida del VD se encuentra en estrecho contacto con la cara posterior del esternon.

Impresión:
Signos de enfermedad de la vía aérea, bronquiolitis respiratoria, alteración insterticial inespecífica y leve enfisema, sugerentes de compromiso secundario a tabaco. Extensa ateromatosis de arterias coronarias y leve ateromatosis aórtica.